HALLAZGOS:
Vía aérea central permeable. Bronquiectasias cilíndricas escasas en lóbulos inferiores asociadas a áreas de atrapamiento aéreo. Opacidad pulmonar en vidrio esmerilado basal posterior derecha sugerente de un foco inflamatorio, mal delimitado. No hay adenopatías ni masas mediastínicas, en particular la región aorto-pulmonar se ve libre. Esófago torácico de características normales. Corazón y grandes vasos sin alteraciones tomográficas, salvo elongación aórtica. Ateromatosis de los troncos supraaórticos, de predominio en subclavia derecha con una placa no calcificada con remodelación positiva a este nivel.

IMPRESIÓN:
Sin evidencias de masas ni adenopatías mediastínicas. Escasa bronquiectasias en lóbulos inferiores, foco inflamatorio basal derecho. Voluminosa placa blanda de arteria subclavia derecha.